Tomografía computada de tórax
Hallazgos: Árbol tráqueo-bronquial principal permeable. No se observan imágenes de condensación. Persiste nódulo subpleural de 10 mm de diámetro, con calcificación central, en el lóbulo superior derecho y pequeño nódulo calcificado de 3 mm en el lóbulo medio, benignos. No se observa derrame pleural ni pericárdico. Corazón de tamaño normal. Calcificaciones en el trayecto de las arterias coronarias Grandes vasos mediastínicos de trayecto normal, permeables. Ateromatosis calcificada del arco aórtico y aorta descendente. El tronco de la arteria pulmonar es de calibre normal. No se observa linfonodos mediastínicos aumentados de tamaño. Algunos linfonodos hiliares bilaterales levemente aumentada de tamaño hasta 8 mm. Espondilosis dorsal. Esqueleto torácico sin lesiones de aspecto agresivo. Secuelas de fracturas costales bilaterales. Reservorio de quimioterapia con extremo distal de catéter en la unión cavoatrial. Hernia hiatal por deslizamiento. Pequeños nódulos hipodensos tiroideos bilaterales.
Impresión: Adenopatías hiliares, inespecíficas. Ateromatosis aortocoronaria. Nódulos tiroideos. Hernia hiatal.